Informe de TC de tórax

Descripción de hallazgos:
Tráquea y bronquios principales permeables. Grandes vasos mediastínicos de trayecto y calibre normal. No se observa dilatación de vasos pulmonares periféricos. Calcificaciones parietales marginales aorticas y coronarias. No se observa condensación ni nódulos de aspecto sospechoso. No se observa derrame pleural. No se observa linfonodos mediastínicos aumentados de tamaño. Corazón de tamaño normal. Sin derrame pericárdico. En relación a la pared inferior del VI se observa una imagen hipodensa, ovalada, de 20 mm, cuya naturaleza no puedo precisar (imagen 192). Esqueleto torácico sin lesiones traumáticas ni destructivas. Marcados cambios degenerativos de la columna dorsal, múltiples osteofitos y disminución de amplitud de altura de cuerpos vertebrales. Signos de daño hepático crónico e hipertensión portal.

Impresión diagnóstica:
Examen pulmonar sin hallazgos sugerentes de enfermedad pulmonar difusa. Opacidad ovalada hipodensa en relación a la pared inferior del VI cuya naturaleza no puedo precisar. Aterosclerosis aórtica y coronaria.